Tomografía computada de tórax

Hallazgos:
Examen limitado por artefacto de movimiento respiratorio y adquisición en espiración. Vía aérea principal permeable, con algunas secreciones en el lumen de la tráquea. Atelectasia parcial de los lóbulos inferiores, mayor a izquierda. Moderado enfisema centrolobulillar bilateral, de predominio en lóbulos superiores. No se observan nódulos pulmonares sospechosos. Nódulo de 3 mm en el segmento superior del lóbulo inferior derecho y nódulo calcificado, benigno de 9 mm en el mismo segmento. Derrame pleural laminar izquierdo. Grandes vasos mediastínicos de calibre y trayecto conservados. Ateromatosis cálcica aórtica y de arterias coronarias. Corazón de tamaño conservado. Linfonodos mediastínicos de tamaño normal, algunos calcificados. Lesión osteolítica del 5° arco costal posterior derecho. Pequeñas imágenes nodulares escleróticas en cuerpo vertebral T2, posiblemente focos de enostosis.

Impresión diagnóstica:
Enfisema pulmonar. Atelectasia parcial de los lóbulos inferiores. Derrame pleural laminar izquierdo. Ateromatosis cálcica aortocoronaria. Lesión lítica del 5° arco costal derecho sugerente de implante secundario.